Hallazgos: Árbol traqueobronquial principal permeable. Persisten los nódulos y masas pulmonares bilaterales de distribución aleatoria, las cuales en su mayoría han aumentado significativamente de tamaño. En particular las de mayor tamaño en control actual se localizan en el lóbulo inferior derecho ( imagen 188) y en el lóbulo inferior izquierdo (imagen 189 ), miden 59mm (antes 40 mm) y 60 mm (antes 42 mm) respectivamente. No se observan focos de condensación. Superficies pleurales sin pericardio un sin alteraciones. Corazón de tamaño normal. Grandes vasos mediastínicos de trayecto y calibre normales. Han aparecido adenopatías mediastínicas paratraqueales derechas, subcarinales e hiliares bilaterales, las de mayor tamaño subcarinales de hasta 15 mm. En cortes visibles del cuello, persiste el conglomerado de adenopatías cervicales izquierdas. Persiste la lesión osteolítica asociada a componente de partes blandas que compromete escápula y cabeza humeral izquierda. No han aparecido nuevas lesiones óseas evidentes en el esqueleto torácico. Reservorio de quimioterapia en región pectoral izquierda, con catéter con extremo distal en vena innominada.
Impresión diagnóstica: Control de nódulos y masas pulmonares bilaterales compatibles con implantes secundarios, las cuales han aumentado significativamente de tamaño con respecto al estudio previo. Han aparecido nuevas adenopatías mediastínicas e hiliares bilaterales. Persiste el conglomerado de adenopatías en la región cervical izquierda. Persistencia de la lesión osteolítica en escápula y húmero izquierdo, no identificando nuevas lesiones óseas evidentes en estudio torácico.